Descripción de hallazgos:
Tráquea y bronquios principales permeables. La masa descrita en el segmento posterior basal del lóbulo inferior izquierdo ha disminuido significativamente su tamaño y actualmente mide 2.3 cm de diámetro transverso, hacia caudal de ella se observa una banda parenquimatosa que probablemente corresponda a cicatríz post quirúrgica, correlacionar con antecedentes. En el parénquima pulmonar se han hecho más evidentes múltiples imágenes nodulares, algunas no evidentes en el estudio previo y miden hasta 11 mm la de mayor tamaño (plano cisural izquierdo). También se han hecho evidentes áreas de opacidad en “vidrio esmerilado” mal delimitadas comprometiendo el lóbulo inferior derecho y lóbulo superior izquierdo y algunos septos engrosados. Persisten conglomerados bilaterales de adenopatías hiliares, que impresionan de similar tamaño que estudio previo, cabe consignar que a izquierda hay ocupación del lumen o bien compresión significativa de la arteria interlobar y ramas basales posteriores para el lóbulo inferior. No se observa adenopatías mediastínicas. Adenopatía supraclavicular izquierda de 2.5 cm y adenopatías en cadena yugular baja derecha de 1.6 cm. No se observa derrame plleural ni pericárdico. La aorta y la arteria pulmonar son de calibre normal. Corazón de tamaño normal, aumento de calibre del ventrículo derecho. Múltiples lesiones óseas, la mayoría escleróticas y algunas mixtas en cuerpos vertebrales dorsales, costillas y esternón. Hay un reservorio de quimioterapia en pared torácica superior izquierda con extremo distal a nivel de la vena cava superior.

Impresión diagnóstica:
Control de lesión neoplásica broncogénica diseminada, disminución de tamaño de la masa principal del lóbulo inferior izquierdo, probablemente por resección quirúrgica parcial. Aumento en la cantidad de los nódulos pulmonares visibles. Las opacidades en “vidrio esmerilado” y engrosamiento septal descritos pudieran corresponder a linfangitis carcinomatosa. Múltiples adenopatías hiliares bilaterales, estables, a izquierda determinando trombosis tumoral de la arteria pulmonar interlobar. Adenopatias cervicales y supraclaviculares. Extensas lesiones secundarias esqueléticas, de predominio esclerótico.